TC de tórax

Hallazgos:
Examen limitado por artefacto por movimiento respiratorio y adquisición en espiración. Vía aérea principal permeable. Severo derrame pleural izquierdo, sin signos de loculación ni realce de las hojas pleurales, que determina atelectasia completa del lóbulo inferior y de gran parte del lóbulo superior. Derrame pleural laminar derecho, con algunas atelectasias subsegmentarias basales. Grandes vasos del mediastino permeables. El tronco arterial pulmonar mide 33 mm. Aumento de tamaño de la aurícula izquierda. Prótesis valvular mitral. Leve cantidad de líquido pericárdico. Linfonodos mediastínicos paratraqueales inferiores derechos de hasta 11 mm. Leve cantidad de líquido y aumento de la densidad del tejido adiposo mediastínico anterior, que impresiona en contexto postquirúrgico. No se observa colecciones mediastínicas delimitadas. Catéter yugular derecho con extremo distal en aurícula derecha. Pequeños nódulos hipodensos tiroideos bilaterales. Moderado enfisema de partes blandas de la pared toracoabdominal, mayor a izquierda. Alambres de esternotomía alineados. No se observa signos de osteolisis esternal. Electrodos epicárdicos.

Impresión:
Severo derrame pleural izquierdo asociado a atelectasia casi completa del pulmón ipsilateral. Derrame pericárdico leve. Aumento de calibre del tronco de la arteria pulmonar. Linfonodos mediastínicos levemente aumentados de tamaño, posiblemente reactivos. Cardiomegalia, con crecimiento de la aurícula izquierda.